TC de tórax
Descripción de hallazgos: Vía aérea principal permeable. Engrosamiento de las paredes bronquiales. Bronquiectasias cilíndricas y quísticas en lóbulos superiores, lóbulo medio y lóbulos inferiores, algo mayores a derecha. No se observa imágenes de condensación. No han aparecido imágenes nodulares parenquimatosas. Persisten imágenes cicatriciales pulmonares bilaterales, con una imagen de 10 mm de aspecto residual en el lóbulo superior derecho de leve mayor tamaño que en examen previo. Patrón de atenuación en mosaico del parénquima pulmonar bilateral. No se observa derrame pleural ni neumotórax. Grandes vasos mediastínicos de calibre normal, con algunas placas de ateroma parcialmente calcificadas aórticas y en tronco supraaórticos. Corazón de tamaño normal. No se observan linfonodos mediastínicos mayores de 10 mm.
Impresión: Control de Granulomatosis de Wegener, sin signos de recidiva actual. Bronquiectasias bilaterales y signos de bronquiolitis constrictiva sin cambios significativos. Ateromatosis cálcica aórtica y de troncos supraaórticos.